TC de tórax

Descripción de hallazgos:
En el territorio vascular pulmonar no se observan defectos de llene que sugieran tromboembolismo actual. El tronco de la arteria pulmonar principal mide 24 mm. Corazón de tamaño normal. La relación ventrículo derecho - ventrículo izquierdo, es menor de 1. Aorta torácica de calibre conservado. Linfonodos hiliares y mediastínicos normales. Tráquea y bronquios permeables, de calibre conservado. Pequeño foco de condensación periférica en el segmento basal lateral del lóbulo inferior izquierdo. No se observan nódulos mayores de 3 mm. Patrón reticular periférico en ambos pulmones, mayor a derecha, que puede corresponder a una enfermedad intersticial inicial.

Impresión:
Examen negativo para tromboembolismo pulmonar actual. Pequeño foco de condensación en el segmento basal lateral del lóbulo inferior izquierdo.